Tomografía computada de tórax
Hallazgos: Examen técnicamente adecuado, con buena opacificación de la arteria pulmonar y sus ramas. No se observa defectos de llene en el árbol arterial pulmonar compatibles con trombos. Tronco de la arteria pulmonar de 27 mm de diámetro. Cámaras cardiacas de tamaño conservado, con relación VD/VI < 1. Pericardio sin alteraciones. Defecto de llene central en segmento distal de la vena yugular derecha. Catéter venoso yugular derecho con extremo distal de vena cava superior. Dilatación de arterias bronquiales, la mayor de 4,5 mm nace del istmo aórtico. Linfonodos mediastínicos paratraqueales derechos de hasta un 10 mm. Árbol traqueo-bronquial principal permeable. Divertículos traqueales de hasta 6 mm. Tubo traqueal con extremo distal a 34 mm de la carina. Signos de lobectomía superior derecha. Elementos de sutura pleurales derechos y espacio post lobectomía ocupado por gas. Hiperinsuflación pulmonar izquierda compensatoria, con desplazamiento mediastínico hacia contralateral. Extenso enfisema centrolobulillar y paraseptal, con mayor compromiso hacia el lóbulo superior izquierdo con presencia de bulas de hasta 70 mm. Nódulo pulmonar de 7 mm en segmento basal lateral del lóbulo inferior izquierdo (imagen 201). Pequeños focos de relleno alveolar peribroncovasculares en lóbulos inferiores. Atelectasias bibasales. Derrame pleural leve derecho y laminar izquierdo. Calcificaciones pleurales derechas. Esqueleto torácico sin lesiones traumáticas ni infiltrativas evidentes. Sonda enteral avanzada hacía el estómago. Vesícula biliar con contenido hiperdenso. Imagen quística de 9 mm en segmento VI hepático. Leve cantidad de líquido libre peritoneal.
Impresión: Examen sin evidencias de tromboembolismo pulmonar. TVP yugular derecha. Pequeños focos de relleno alveolar en lóbulos inferiores, que pueden ser de origen inflamatorio -infeccioso. Leve derrame pleural derecho y laminar izquierdo. Severo enfisema pulmonar buloso. Nódulo pulmonar izquierdo de naturaleza indeterminada. Dilatación de arterias bronquiales.